Tomografía computada de tórax
Hallazgos: Árbol tráqueo-bronquial principal permeable. Pulmones bien insuflados. Se observan algunas bandas atelectásicas subsegmentarias en segmento anterior de LSD, língula y segmento basal lateral de LII. Se observa nódulo de 4 mm en segmento posterior de LSD y nódulos menores de 3 mm en segmento basal anteromedial de LII y segmento apicoposterior de LSI. No se observa derrame pleural. Grandes vasos mediastínicos de trayecto y calibre normal. Corazón de tamaño normal. Se observa adenopatía pretraqueal de 1 cm de diámetro. Nodulo hipodenso bien delimitado subcutáneo de 4.4 x 3.1 cm superficial a escápula derecha.
Impresión diagnóstica: Atelectasias subsegmentarias. Pequeños nódulos pulmonares de naturaleza indeterminada. Nódulo subcutaneo dorsal, se sugiere caracterizar con ultrasonido.